Descripción de hallazgos: Se logra adecuado contraste a nivel de arteria pulmonar. Vena cava izquierda persistente tortuosa, de 1,8 cm de diámetro, desembocando en vena pulmonar superior izquierda. No se observan shunt a tronco de arteria pulmonar ni a sus ramas. Arteria pulmonar a nivel de la bifurcación de calibre aumentado, mide 30mm. No se observan defectos de llene sugerentes de trombos. Corazón aumentado de tamaño, principalmente a expensas de aurícula y ventrículo derechos. Reflujo de contraste a las venas hepaticas. Aorta de calibre normal con placas cálcicas parietales. Árbol tráqueo-bronquial principal permeable. Pulmones hipoinsuflados. En parenquima pulmonar se identifica patrón en mosaico que puede estar en el contexto de hipoinsuflación. Derrame pleural leve a izquierda. Adenopatías mediastínicas, la mayor en ubicación paratraqueal superior derecha de 12 mm de diámetro menor. Atelelectasias subsegmentarias. Tiroides aumentada de tamaño Lesión hepática hipodensa en lóbulo izquierdo
Impresión diagnóstica: Vena cava izquierda persistente que desemboca en vena pulmonar. Signos de sobrecarga del ventrículo derecho e hipertensión pulmonar. Reflujo tricuspideo. Derrame pleural izquierdo. Adenopatías mediastínicas. Cardiomegalia. Bocio difuso Lesión hepática hipodensa.